Informe de TC de tórax
Hallazgos: Sospecha de coartación aórtica, hipertensión arterial desde los 17 años, sospecha de etiología secundaria. Hallazgos. Aorta torácica permeable y de calibre normal en todos sus segmentos. No se observa flap de disección, hematoma intramural ni cambios inflamatorios perivasculares. En particular, no se observa coartación. Troncos supraaórticos, tronco celíaco, arteria mesentérica superior y arterias renales permeables y de calibre normal en sus orígenes. El origen de las arterias coronarias es normal. Válvula aórtica morfológicamente tricúspide. Tronco arterial pulmonar dilatado, mide 34 mm. Corazón aumentado de tamaño por dilatación de las cavidades izquierdas, el VI tiene un diámetro final diastólico de 63 mm y final sistólico de 49 mm, la pared septal mide 9 mm y la pared lateral 12 mm. Fracción de eyección estimada del VI en un 44%. La pared lateral del VD también está engrosada, mide 4 mm. No se observa derrame pericárdico. No se identificaron adenopatías. Pequeña hernia hiatal por deslizamiento. No se observa derrame pleural. Vía aérea principal permeable. Banda atelectásica del lóbulo inferior izquierdo. No se observa focos de condensación ni nódulos de carácter sospechoso. Sin lesiones óseas de carácter agresivo.
Impresión diagnóstica: Dilatación de cavidades cardíacas izquierdas e hipertrofia biventricular. Dilatación de la arteria pulmonar, sugerente de hipertensión pulmonar. Hernia hiatal.